TC DE TÓRAX

HALLAZGOS:
Pulmones hipoinsuflados. Árbol tráqueo-bronquial principal permeable. No se observan imágenes de condensación ni nódulos mayores a 4 mm. No se observa derrame pleural. Tenues opacidades en vidrio esmerilado bilaterales perihiliares ubicadas en posiciones de declive asociadas a tenue engrosamiento septal interlobulillar, atribuibles a la falta de insuflación. Atelectasias basales bilaterales Corazón de tamaño aumentado principalmente en cavidades izquierdas. El tronco de la arteria pulmonar mide 20 mm. No se observa derrame pericárdico. Grandes vasos mediastínicos de calibre y trayecto conservado. Placas ateromatosas calcificadas aórticas y de vasos supraaórticos. No se observan linfonodos mediastínicos aumentados de tamaño. No se observan lesiones óseas traumáticas ni destructivas en el esqueleto torácico.

IMPRESIÓN:
Cardiomegalia. Ateromatosis aórtica y vasos supraaórticos.